Hallazgos:
Tráquea permeable, con bronquiectasias lóbulo superior derecho, lóbulo medio y língula, en esta última de bronquiectasias han aumentado de tamaño y han cambiado su morfología predominantemente cilíndrica a varicosa, presentando un mayor contenido nodular endobronquial que en examen previo. Esto se asocia a atelectasia de dicho lóbulo y algunos nódulos centrolobulillares en la periferia. Impactación mucosa en lóbulo inferior izquierdo y segmento posterior del lóbulo superior derecho. El resto del árbol bronquial está permeable. Banda cicatricial apical derecha. Los nódulos pulmonares ya presentes en estudio previo, no han cambiado de tamaño. El mayor mide 6 mm en el lóbulo medio (imagen 220). No han aparecido nuevos nódulos. Pleura sin alteraciones. Corazón de tamaño normal. Pericardio sin alteraciones. Grandes vasos mediastínicos de trayecto y calibre normal. Placas de ateroma hipodensas aórticas. No se observa linfonodos mediastínicos aumentados de tamaño. No se observa lesiones óseas infiltrativas. Pectus excavatum.

Impresión diagnóstica:
Bronquiectasias bilaterales, con aumento del compromiso inflamatorio y atelectásico lingular y algunos signos sugerentes de colonización fúngica en este lóbulo. Pequeños nódulos pulmonares sin cambios respecto a estudio previo. Ateromatosis aórtica.